Hallazgos: Vía aérea central principal permeable. No se focos de condensación ni nódulos pulmonares mayores de 5 mm. Nódulo calcificado en lóbulo medio, benigno. Bandas atelectásicas en lóbulo inferior izquierdo, asociadas a disminución de volumen. Dilatación del tronco de la arteria pulmonar, que mide 36 mm. Aorta torácica de calibre normal, con placas ateromatosas calcificadas en el arco y aorta descendente. Corazón de tamaño normal. Extensas calcificaciones en vasos coronarios. Moderado derrame pericárdico, con un espesor de hasta 22 mm de densidad líquida. Adenopatías mediastínicas paratraqueales superiores e inferiores derechas de hasta 15 mm, hiliares bilaterales de hasta 13 mm y una paraaórtica de 10 mm, que tienen algunas calcificaciones. Esqueleto torácico sin lesiones agresivas evidentes. Cálculos vesiculares, divertículos colónicos.
Impresión: Moderado derrame pericárdico. Dilatación del tronco de la arteria pulmonar. Ateromatosis aórtica y coronaria. Adenopatías mediastínicas e hiliares bilaterales. Colecistolitiasis y divertículos colónicos.